Descripción de hallazgos: Tráquea y bronquio fuente derecho permeables, con secreciones y tapones mucosos en algunos en bronquios segmentarios de ambos lóbulos inferiores. Colapso del bronquio fuente izquierdo en su segmento distal, que puede estar acentuado en contexto de hipoinsuflación. Pulmones poco insuflados, con focos de condensación en los segmentos basales posterior y lateral y a nivel de la bifurcación de los bronquios del lóbulo inferior derecho. También se aprecian pequeños nódulos en vidrio esmerilado de distribución peribronquial en el segmento posterior del lóbulo superior derecho y en el lóbulo inferior izquierdo. Atelectasias en ambas bases. Pequeña calcificación de 3 mm, en la língula, benigna. Derrame pleural laminar a derecha. Pericardio sin alteraciones. Corazón de tamaño normal. Calcificaciones en vasos coronarios. Aorta levemente elongada, con tenues calcificaciones. Arteria subclavia derecha aberrante, de curso retro esofágico. No se observan linfonodos mediastínicos aumentados de tamaño. Imagen hipodensa en el cuerpo vertebral de T11, con aspecto de un hemangioma. Aumento difuso del tamaño de la glándula tiroides. Sonda enteral con extremo distal infradiafragmático.
Impresión diagnóstica: Focos de condensación del campo pulmonar derecho y opacidades nodulares multifocales sugerentes de un proceso inflamatorio - Infeccioso. Signos de colapso del bronquio fuente izquierdo en espiración. Leve derrame pleural derecho. Ateromatosis aortocoronaria. Bocio.